TC de tórax

Descripción de hallazgos:
Examen técnicamente adecuado, con buena opacificación de la arteria pulmonar y sus ramas. Defectos de llene centrales en las ramas para el segmento apical y anterior del LSD, segmentarias para el lóbulo medio, en las ramas para todos los segmentos basales del LID, en rama subsegmentaria apicoposterior del LSI, segmento anterior del LSI y basal anterior del LII todos compatibles con trombos agudos. El tronco de la arteria pulmonar mide 23 mm de diámetro. Cámaras cardiacas de tamaño conservado, con relación VD/VI < 1. No se observa derrame pericárdico. Algunas calcificaciones coronarias. Grandes vasos mediastínicos de trayecto y calibre habitual. Ateromatosis parcialmente calcificada de vasos supraaórticos, con una placa hipodensa que determina estenosis en origen de la arteria subclavia izquierda de aproximadamente un 60-70%. No se observa linfonodos mediastínicos aumentados de tamaño. Derrame pleural bilateral moderado, algo mayor a derecha, sin signos de loculación. Arbol traqueo-bronquial principal permeable. Tenues opacidades en vidrio esmerilado de distribución peribroncovascular, que comprometen todos los lóbulos y se asocia a escaso engrosamiento septal. No se observan focos de condensación ni nódulos pulmonares mayores de 5 mm. Dilatación esofágica, con abundante contenido líquido en su lumen. Esqueleto torácico sin lesiones de aspecto agresivo. Fractura de la cuarta costilla izquierda con signos de consolidación en evolución y esclerosis desde la quinta a la séptima que deben corresponder a fracturas no desplazadas. Lesión hipondensa inespecífica en cuerpo vertebral de T2.

Impresión diagnóstica:
Tromboembolismo pulmonar agudo segmentario bilateral, sin signos de sobrecarga ventricular derecha. Signos de leve edema intersticial. Derrame pleural bilateral moderado. Ateromatosis coronaria y de vasos supraaórticos, con estenosis moderada en el origen de la subclavia izquierda. Fracturas costales izquierdas.